Tomografía computada de tórax

Hallazgos:
Vía aérea principal permeable. Leve enfisema paraseptal, sin cambios significativos. Escasas opacidades nodulares centrolobulillares en vidrio esmerilado en el segmento anterior del lóbulo superior derecho. No se observa focos de condensación ni nódulos pulmonares mayores de 4 mm. Superficies pleurales y pericardio sin alteraciones. Corazón de tamaño normal. Grandes vasos mediastínicos de trayecto y calibre normales. Ateromatosis calcificada aortocoronaria. Significativa disminución de tamaño de las adenopatías retrocrurales, la de mayor tamaño mide actualmente 5 mm en el eje menor (previo 16 mm). Esqueleto torácico sin lesiones destructivas. Cambios degenerativos de segmentos dorsales medios. Reservorio quimioterapia subcutáneo pectoral derecho con catéter con extremo distal en aurícula derecha.

Impresión:
Pequeñas opacidades centrolobulillares pulmonares derechas, de aspecto inflamatorio. Resolución de las adenopatías retrocrurales. Ateromatosis calcificada aortocoronaria. Leve enfisema pulmonar.